Informe de TC de tórax

Hallazgos:
Examen técnicamente adecuado, con buena opacificación de la arteria pulmonar y sus ramas, y la aorta. Aorta torácica de calibre y trayecto conservados en todos sus segmentos. Extenso hematoma intramural, que compromete todo el arco aortico y se extiende a caudal a través de la aorta descendente hasta la porciòn inmediantamente superior a la emergencia de las arterias renales, sin compromiso de grandes ramas. En este mismo hematoma a nivel de la carina y de la aurícula izquierda se observa pequeñas ulceras, menores de 3 mm de profundidad. El espesor máximo del hematoma es de 19 mm a nivel del itsmo. No se observan defectos de llene en el árbol arterial pulmonar compatibles con trombos. Tronco de la arteria pulmonar de 27 mm de diámetro. Cámaras cardiacas de tamaño conservado, con relación VD/VI < 1. Adenopatías precarinales que miden hasta 16 mm de diámetro mayor. Superficies pleurales y pericardio sin alteraciones. Árbol traqueo-bronquial principal permeable. Pulmones adecuadamente insuflados. Lesión retráctil y con bronquiectasias en al ápice pulmonar derecho. Pequeña atelectasia basal posterior derecha. En el segmento anterior del LSI se observa un nódulo calcificado de 6 mm. Cambios degenerativos de la columna dorsal, con formación de osteofitos marginales. Aorta abdominal elongada, con algunas placas ateromatosas calcificadas en un trayecto, arterias iliacas comunes, iliacas internas e iliacas externas permeables y de calibre conservado. Tronco celiaco y arteria mesentérica superior permeables, sin áreas de estenosis. Arteria mesentérica inferior permeable. Arterias renales permeables, sin áreas de estenosis. Eje porto-espleno-mesentérico y venas hepáticas permeables. Vena cava inferior y venas iliacas comunes, iliacas internas e iliacas externas permeables, de calibre y trayecto normales. Hígado de forma, tamaño y densidad normales, sin lesiones focales. Vía biliar de calibre normal. Vesícula biliar distendida, de pared fina, con contenido homogéneo. Páncreas, bazo, riñones y glándulas suprarrenales de forma y tamaño normales. No se observa nefrolitiasis ni hidronefrosis. Vejiga distendida, de pared fina, con contenido homogéneo. Próstata aumentada de tamaño, mide hasta 50 mm de diámetro transverso. Estómago poco distendido. Intestino delgado y colon de disposición y calibre normales. Divertículos aislados a nivel de colon descendente, sin signos de complicación. Apéndice vermiforme de calibre conservado. No se observa líquido libre peritoneal ni linfonodos retroperitoneales mayores a 10 mm.

Impresión:
Hematoma intramural aortico, sin compromiso actual de la aorta ascendente, corresponde a clasificación Stanford B con extensión retrograda al arco. Pequeñas ulceras de la superficie del hematoma a la altura de la carina y auricula izquierda, sin signos de disección actual. No se observaron signos de tromboembolismo pulmonar. Ateromatosis aortica. Lesión pulmonar apical derecha, de aspecto secuelar. Adenopatías precarinales de aspecto inespecífico. Pequeño nódulo calcificado, de aspecto no agresivo en el LSI: Pequeña atelectasia basal posterior derecha. Espondilosis dorsal. Diverticulosis de colon, sin signos de complicación. Aumento del volumen prostático.